TOMOGRAFÍA COMPUTADA DE TÓRAX

HALLAZGOS:
Aurícula izquierda de calibre en limite normal alto. Presenta cinco venas pulmonares (3 a derecha y 2 a izquierda): Superior derecha: ostium 14 x 10mm y bifurcacion a 12 mm. Media derecha: ostium 8x6 mm bifurcada a 17 mm Inferior derecha 13 x 15 mm bifurcada a 14 mm Superior izquierda: ostium 16 x 8 mm bifurcada a 12 mm Inferior izquierda: ostium 14 x 10 mm bifurcada a 16 mm. Orejuela de la AI permeable. El esofago no cursa cercano al ostium de las venas pulmonares. Vía aérea principal traqueo bronquial permeable. Patrón en mosaico, asociado a algunas imágenes de vidrio esmerilado basales posteriores derechas, que impresiona como hipoventilatorio. No se observan nódulos pulmonares. Superficies pleurales y pericárdicas normales. Grandes vasos mediastínicos de calibre y trayecto normal. El tronco de la arteria pulmonar mide 25 mm y la aorta ascendente mide 26 mm. No se observan linfonodos mediastínicos de más de 10 mm en su diámetro menor. Adenopatía hiliar derecha de 12 mm. No se observan lesiones óseas destructivas en el esqueleto torácico.

IMPRESIÓN:
Aurícula izquierda de configuración normal, 5 venas pulmonares. Adenopatía hiliar derecha.